Informe de TC de tórax
Hallazgos: Aorta torácica permeable, en todos sus segmentos, sin hematomas parietales, cambios inflamatorios ni flap de disección. Medidas de la aorta: Anillo valvular aórtico: 28 x 25 mm. Porción sinusal: 37 x 33 mm. Unión sino-tubular: 34 x 32 mm. Aorta ascendente proximal: 41 x 38 mm. Aorta ascendente distal: 36 x 34 mm. Arco aórtico transverso: 31 x 23 mm. Arco aórtico distal: 26 mm. Istmo: 22 mm. Aorta descendente: 21 mm. El tronco la arteria pulmonar de 29 mm de diámetro. Corazón de tamaño normal. Escaso líquido pericárdico. Válvula aórtica bicúspide, con severa calcificación de los velos, el score de calcio de la válvula aórtica es de 3120 UA, en su porción no calcificada se observa un engrosamiento nodular de 6.5 mm, que pueden corresponder a vegetaciones. No se observa colecciones perivalvulares. Calcificaciones en las arterias coronarias. Origen de la arteria coronaria izquierda en el seno no coronario, sin anomalías hemodinámicamente significativas del trayecto coronario. La ACD está a 14 mm del plano valvular y la ACI a 12 mm. Linfonodos mediastínicos de tamaño normal. Superficies pleurales sin alteraciones. Árbol traqueo-bronquial principal permeable. No se observa focos de condensación ni nódulos pulmonares de carácter sospechoso. Esqueleto torácico sin lesiones traumáticas ni infiltrativas evidentes. Lesión quística renal izquierda exofítica de 20 mm.
Impresión: Signos de valvulopatía aórtica en válvula bicúspide, con imagen sugerente de vegetación. Leve dilatación de aorta ascendente. Ateromatosis coronaria.